TC DE TÓRAX

DESCRIPCIÓN DE HALLAZGOS:
Pulmones bien insuflados. La tráquea y bronquios principales permeables, de calibre y trayecto conservados. Se observan calcificaciones en las paredes de los bronquios segmentarios bilaterales. Grandes vasos mediastínicos de trayecto normal. La aorta ascendente mide 35 mm, la aorta descendente mide 24 mm. El tronco de la arteria pulmonar mide 31 mm. Algunas placas de ateromas calcificadas en cayado aórtico. En el hilio derecho se observa una adenopatía completamente calcificada de 10 x 8 mm. Corazón de tamaño normal, no se observa derrame pericárdico. En el segmento lateral del lóbulo medio derecho se observan dos nódulos calcificadas menores de 4 mm. En el segmento superior del lóbulo inferior derecho se observa un nódulo periferico de 4 mm. En el segmento lingular superior izquierdo se observa un nódulo de 3.2 mm. Finas bandas atelectásicas subsegmentarias basales izquierdas. No se observa derrame pleural ni neumotórax. Dilatación del esófago.

IMPRESIÓN:
Nódulos pulmonares calcificados de aspecto benigno a derecha. Nódulos pulmonares de aspecto indeterminado bilaterales. Ateromatosis cálcica a nivel del cayado aórtico. Sin evidencias de fibrosis pulmonar. Dilatación del esófago, concordante con patología de base.